Informe de TC de tórax

Hallazgos:
Examen técnicamente adecuado, con buena opacificación de la arteria pulmonar y sus ramas. No se observan defectos de llene en el árbol arterial pulmonar compatibles con trombos. Tronco de la arteria pulmonar de 27 mm de diámetro. Cámaras cardiacas de tamaño conservado, con relación VD/VI < 1. Grandes vasos mediastínicos sin alteraciones. Pericardio sin alteraciones. Árbol traqueo-bronquial principal permeable. Múltiples nódulos y masas pulmonares bilaterales de densidad homogénea distribuidas en todos los lóbulos, con aparición de nuevas lesiones ,algunas de mayor tamaño que en estudio previo, que infiltra venas pulmonares superior e inferior izquierdas. Adenopatías mediastínicas de mayor tamaño que en estudio previo, la de mayor tamaño subaortica mide 41 mm (antes media 28 mm). Atelectasias bibasales, con compromiso mayor compromiso del lóbulo inferior izquierdo. Ha disminuido el derrame pleural derecho. Derrame pleural izquierdo de mayor cuantía con tubo de drenaje pigtail bien posicionado en la región basal lateral del espacio pleural.

Impresión diagnóstica:
Examen sin evidencias de tromboembolismo pulmonar. Signos de progresión de enfermedad metastásica. Derrame pleural izquierdo de mayor cuantía con tubo de drenaje pigtail bien posicionado en la región basal lateral del espacio pleural. Derrame pleural derecho de menor cuantía que en estudio previo.